TC DE TÓRAX

HALLAZGOS:
Se obtiene un adecuado contraste de la arteria pulmonar y sus ramas. El tronco de la arteria pulmonar mide 2.8 cm de diámetro. Se observa defecto de llene parcial rodeado de contraste de la arteria pulmonar derecha a nivel de la rama interlobar, la rama del segmento superior del lóbulo inferior derecho, rama del segmento basal lateral derecho. Atelectasia de segmentos basales del lóbulo superior en el lóbulo inferior derecho. Múltiples imágenes de relleno alveolar bilaterales. Derrame pleural bilateral. Se observa una mayor cantidad de medio de contraste y dilatación de ventrículo y aurícula derecha. Reflujo de medio de contraste hacia vena cava inferior y venas suprahepaticas.

IMPRESIÓN DIAGNÓSTICA:
Hallazgo compatible con TEP agudo de rama interlobar de arteria pulmonar derecha, con compromiso subsegmentario basal. Signo sugerente de sobrecarga o falla ventricular derecha. Derrame pleural bilateral moderado a izquierda.